TOMOGRAFÍA COMPUTADA DE TÓRAX
DESCRIPCIÓN DE HALLAZGOS: Árbol tráqueo-bronquial principal permeable. Grandes vasos mediastínicos de trayecto y calibre normal. Banda atelectásica basal izquierda. Se identifican múltiples nódulos sólidos en ambos campos pulmonares, el mayor mide 12 mm y se ubica en la periferia del segmento medial del LMD. Cuatro nódulos calcificados de 5 mm en lóbulo inferior izquierdo. No se observa derrame pleural. Adenopatías hiliar derecha de 14 mm. y paratraqueal inferior derecha de 13 mm. Corazón de tamaño normal. Imagen esclerótica del pediculo derecho de cuerpo vertebral D1.
IMPRESIÓN: Nodulos pulmonares de naturaleza indeterminada. Adenopatias mediastinicas y en hilio derecho.